Hallazgos: Tráquea y bronquios principales permeables. Respecto del compromiso pulmonar este ha disminuido significativamente, persistiendo escasas áreas de aumento de la atenuación en vidrio esmerilado en el segmento anterior del lóbulo superior derecho. Se ha resuelto el derrame pleural bilateral, y la atelectasia pasiva de los lóbulos inferiores persistiendo pequeñas atelectasias subsegmentarias basales mayor a izquierda. No se han agregado nódulos ni masas pulmonares. No se observa signos de fibrosis. No hay adenopatías mediastínicas, derrame pericárdico laminar. Sonda enteral con extremo distal dirigido hacia el abdomen. No hay neumotórax.
Impresión: Disminución significativa de las opacidades en vidrio esmerilado bilaterales y del derrame pleural, sin aparición de nuevas lesiones pulmonares. Ateromatosis aorto coronaria.